Informe de TC de tórax

Descripción de hallazgos:
Tráquea y árbol bronquial principal permeable. Algunas imágenes de impactación mucosa en lóbulos superiores. No se observan focos de condensación. Algunos de los nódulos pulmonares en control han aumentado de tamaño, a modo de ejemplo; el nódulo adyacente a la cisura izquierda mide actualmente 10 mm y antes 4mm (imagen 261), dos nódulos del LII que antes eran de 6 mm, actualmente miden 8 mm y 12mm (imagen 283 y 285), este último de mayor tamaño además muestra bordes espiculados . En el segmento basal posterior del LII, ha aparecido un nódulo de 8 mm (imagen 279), manteniéndose estable otro de 8mm ya conocido en el mismo segmento. Han aparecido además otros pequeños nódulos, menores de 4 mm en ambos lóbulos superiores y lóbulo medio. Los nódulos subpleurales del lóbulo superior e inferior derechos, y el nódulo del segmento lateral del lóbulo medio, se mantienen sin cambios. Enfisema pulmonar centrolobulillar leve y paraseptal sustancial, sin cambios significativos. Se mantienen las atelectasias lineales en ambos lóbulos inferiores. No se observa derrame pleural. Corazón de tamaño normal, sin derrame pericárdico. Tenues calcificaciones en velos de la válvula aórtica. Grandes vasos mediastínicos de calibre normal. Ateromatosis mixta del arco y aorta descendente y vasos supraaórtico. Arterias bronquiales dilatadas sin variación. Han aparecido adenopatías hiliares bilaterales,de hasta 12 mm a izquierda y otra mediastínica adyacente al aspecto posterior de la aurícula izquierda. Hernia hiatal. No se identifican lesiones óseas de aspecto agresivo evidentes. Reservorio de quimioterapia en región pectoral izquierda, con extremo distal de catéter en vena innominada.

Impresión:
Aumento de tamaño de algunos nódulos pulmonares en control y aparición de nuevos nódulos, los de mayor tamaño del LII sospechosos de compromiso secundario. Han aparecido adenopatías hiliares bilaterales. Enfisema pulmonar. Ateromatosis aórtica y de vasos supraaórticos.